TC de tórax
Descripción de hallazgos: Árbol traqueo-bronquial principal permeable. Leve engrosamiento de la pared bronquial, junto con pequeños focos de impactación mucosa. Leve enfisema centrolobulillar y paraseptal en las regiones superiores. Leve a moderado retículo de distribución subpleural de predominio en las regiones basales posteriores asociado a bronquieclectasias. En la regiones basales el compromiso tiene relativo respeto subpleural. Nódulos cisurales de 2 y 4 mm (imágenes 153 y 159) compatibles con linfonodos. No se identifican nódulos pulmonares sospechosos Superficies pleurales y pericardio sin alteraciones. Corazón de tamaño normal. Grandes vasos mediastínicos de trayecto y calibre normales. Placas de ateroma en la pared aórtica. No se observan linfonodos mediastínicos aumentados de tamaño. Esqueleto torácico sin lesiones traumáticas ni infiltrativas evidentes. Lesiones focales hepáticas hipodensas en el segmento IV, VII, VIII. Lesión hipervascular en el segmento V.
Impresión diagnóstica: Leve enfisema pulmonar. Enfermedad pulmonar intersticial que plantea el diagnóstico diferencial entre una enfermedad intersticial relacionada al tabaco y NSIP. Ateromatosis aórtica. Lesiones focales hepáticas conocidas.